Hallazgos:
Vía aérea central permeable. Ha aumentado significativamente en vidrio esmerilado pulmonar bilateral, prácticamente compromete todo el pulmón derecho y parcheado en gran parte del pulmón izquierdo, de predominio superior, se asocia en algunas regiones a engrosamiento septal liso constituyendo un patrón "en empedrado". No se observa focos de condensación. Derrame pleural bilateral moderado, menor que en examen previo y sin signos de organización. Grandes vasos mediastínicos de calibre normal. Calcificaciones parietales ne la aorta. Corazón de tamaño normal, no se observa derrame pericárdico. Nódulos hipodensos tiroideos. No se observa adenopatías según criterio de tamaño. Sin lesiones óseas de carácter agresivo. Secuelas de fracturas costales anteriores izquierdas.

Impresión:
Vidrio esmerilado difuso bilateral que plantea el diagnóstico diferencial de origen inflamatorio (p.ej. neumonía viral) y distress respiratorio sobreagregado. Disminución del derrame pleural bilateral. Ateromatosis aórtica. Nódulos tiroideos.